Hallazgos: Árbol tráqueo-bronquial principal permeable. Grandes vasos mediastínicos de trayecto y calibre normal. Pulmones bien insuflados, sin sombras de condensación. Pequeño nódulo de 2mm en el segmento superior del lobulo inferior derecho. Leve derrame pleural derecho. No se observa linfonodos mediastínicos aumentados de tamaño. Corazón de tamaño normal. Pequeña hernia hiatal por deslizamiento.
Impresión: Derrame pleural laminar derecho. Nódulo pulmonar derecho de naturaleza inespecifica.